TC DE TÓRAX

HALLAZGOS:
Vía aérea principal permeable. No se observan imágenes de condensación. Nódulos pulmonares de 4 mm en el segmento lateral del lóbulo medio y de 3 mm en el segmento anterior del lóbulo superior izquierdo. No se observa derrame pleural. Tronco de la arteria pulmonar de calibre normal. Aorta torácica de calibre conservado, no hay calcificación significativa en aorta ascendente, leve calcificación del arco. Extensas calcificaciones en el plano valvular aórtico. Como variante, la arteria vertebral izquierda se origina del arco aórtico. Aumento de tamaño del ventrículo izquierdo. En la región septoapical del lumen del VI hay un trombo adosado de 22 x 10 mm. Calcificaciones en arterias coronarias. Linfonodos mediastínicos de tamaño normal. Linfonodo hiliar derecho de hasta 6 mm. Cálculo de 32 mm en el lumen vesicular.

IMPRESIÓN:
Pequeños nódulos pulmonares bilaterales de naturaleza indeterminada. Ateromatosis cálcica aórtica y de arterias coronarias, con leve compromiso de la aorta descendente. Signos de valvulopatía aórtica. Trombo intraventricular izquierdo. Colelitiasis.